Informe de TC de tórax
Hallazgos: Árbol traqueogronquial permeable. Algunos micronódulos pulmonares bilaterales, dispersas, bien definidos y otros con atenuación en vidrio esmerilado, de predominio medio. Leve engrosamiento de paredes de bronquios segmentarios. No se evidencia atrapamiento aéreo. No se observan focos de condensación ni nódulos sospechosos mayores de 5mm. Se observan opacidades reticulares asociadas a escasas bronquiolectasias adyacentes a columna dorsal, que impresiona esperable en relación a cambios osteodegenerativos. Superficies pleurales y pericardio sin alteraciones. Corazón de tamaño normal. Grandes vasos mediastínicos de trayecto y calibre conservados. Placas de ateroma calcificadas en aorta y vasos coronarios. Leve dilatación esofágica con pared de grosor conservado. No se observan lesiones de carácter infiltrativo en esqueleto torácico. Quistes subcondrales claviculares bilaterales.
Impresión: Escasos nódulos centrolobulillares dispersos, sin otros hallazgos asociados, que pueden estar en contexto microaspiración crónica. Leve dilatación esofágica. Ateromatosis aortocoronaria.